TC de tórax

Antecedentes:
Cáncer de colon etapa IV, en QMT. Cáncer renal en seguimiento. Se compara con estudios de agosto de 2017.

Hallazgos:
Árbol traqueo-bronquial principal permeable. Leve ascenso del hemidiafragma izquierdo. No han aparecido focos de condensación ni nódulos sospechosos. Pequeño nódulo paracisural derecho de 6 mm, de bordes poligonales, sin cambios significativos desde 2015 (imagen 243). Superficies pleurales y pericárdicas sin alteraciones. Corazón de tamaño normal, algunas calcificaciones en la arteria coronaria DA. Grandes vasos mediastínicos de trayecto y calibre normales. Ateromatosis calcificada del arco aórtico. No se identifica adenopatías mediastínicas ni hiliares. El estudio con ventana ósea no muestra lesiones torácicas destructivas. Tornillos en la cabeza humeral derecha. Catéter con reservorio de quimioterapia cuyo extremo distal está en la aurícula derecha.

Impresión:
Examen sin evidencia de diseminación intratorácica. Ateromatosis aortocoronaria.